Descripción de hallazgos:
Examen técnicamente adecuado, con buena opacificación de la arteria pulmonar y sus ramas. Defectos de llene compatibles con tromboembolismo pulmonar en las ramas para los lóbulos, superior, medio e inferior a derecha y para el lóbulo superior izquierdo, así como también en las ramas de la língula. Tronco de la arteria pulmonar de calibre normal, mide 23 mm de diámetro. Cámaras cardiacas de tamaño conservado, con relación VD/VI menor a 1. Grandes vasos mediastínicos sin alteraciones. No se observan linfonodos mediastínicos aumentados de tamaño. Superficies pleurales y pericardio sin alteraciones. Árbol traqueo-bronquial principal permeable. Atelectasias segmentarias bilaterales en los lóbulos inferiores. Foco de condensación de aspecto triangular en la base pulmonar derecha sugerente de infarto pulmonar. No se observan nódulos pulmonares sospechosos. Esqueleto torácico sin lesiones. Clips de colecistectomía en el hilio hepático.

Impresión diagnóstica:
Tromboembolismo pulmonar bilateral, según lo descrito, sin signos de sobrecarga ventricular derecha. Signos de infarto pulmonar derecho. Atelectasias segmentarias bibasales. NOTA: Se notifica telefónicamente al Dr. [NOMBRE] (Urgencia) sobre hallazgos de tromboembolismo pulmonar, a las 16:00 de hoy.